INFORME DE TC DE TÓRAX
HALLAZGOS: Los nódulos pulmonares permanecen sin cambios de morfología ni tamaño, excepto un nódulo ubicado en el segmento posterior del lóbulo inferior izquierdo que previamente media 3 mm y actualmente mide 6,5 mm. No se observa aparición de otros nódulos. No se observan focos de condensación. Enfisema pulmonar. Superficies pleural normales. Grandes vasos de trayecto y calibre conservado. Placas de ateromas calificadas en las paredes aórticas y arterias coronarias. Adenopatías mediastínicas sin cambios significativos. Corazón de tamaño normal. Pericardio sin alteraciones. Lesiones óseos líticas derechas, sin cambios significativos. No se observa aparición de otras lesiones.
IMPRESIÓN: Crecimiento aislado de un nódulo pulmonar ubicado en el segmento posterior del lóbulo inferior izquierdo. Resto de los nódulos sin cambios. Lesiones óseas y adenopatías mediastínicas estables.